Informe de TC de tórax
Hallazgos: Examen técnicamente adecuado, con buena opacificación de la arteria pulmonar y sus ramas. No se observan defectos de llene en el árbol arterial pulmonar compatibles con trombos. Tronco de la arteria pulmonar de 28 mm de diámetro. Cámaras cardiacas de tamaño conservado, con relación VD/VI < 1. Grandes vasos mediastínicos de calibre conservado. Arteria subclavia derecha aberrante como variante, de curso retro esofágico. Placas ateromatosas calcificadas aórticas y en vasos supraaórticos. No se observan linfonodos mediastínicos ni axilares aumentados de tamaño. Linfonodos subcarinal de 12 mm y pequeño linfonodo en cadena mamaria interna derecha de 3 mm, que no han variado de tamaño. Linfonodo paratraqueal derecho parcialmente calcificado. No se observa derrame pleural. Pericardio sin alteraciones. Árbol traqueo-bronquial principal permeable. En ambos campos pulmonares se observan algunos focos de condensación algo nodulares o alargados, de localización predominante periférica en las regiones basales de ambos pulmones y que se asocian a algunas bronquiectasias quísticas subpleurales en ambas bases pulmonares. Respecto a examen previo disponible estos focos de condensación, que eran sugerentes de neumonía organizada, han disminuido significativamente en tamaño y extensión. Persisten algunos nódulos sólidos de hasta 6 mm (a modo de ejemplo imágenes 47, 60, 141 a derecha y 69, 74, 75 a izquierda), que no han variado de tamaño. No han aparecido nuevos nódulos pulmonares. Esqueleto torácico sin lesiones traumáticas ni destructivas evidentes. Cambios postquirúrgicos de mastectomía bilateral y linfadenectomía izquierda, con calcificaciones puntiformes en región pectoral izquierda y algunas bandas parenquimatosas.
Impresión: Examen sin evidencias de tromboembolismo pulmonar. Condensaciones pulmonares periféricas, que han disminuido significativamente con respecto estudio del 2010, con las características de neumonía organizada y algunos elementos de fibrosis (bronquiectasias). Nódulos pulmonares bilaterales, sin cambios de tamaño. Ateromatosis aórtica y de vasos supraaórticos.